TC de tórax
Descripción de hallazgos: Árbol tráqueo-bronquial principal permeable. Grandes vasos mediastínicos de trayecto y calibre normal. Calcificaciones coronorias. Pulmones bien insuflados, sin imágenes de condensación. Nódulo de 5 mm en relación a cisura mayor derecha, sin cambios. No se observa derrame pleural. No se observa linfonodos mediastínicos aumentados de tamaño. Corazón de tamaño normal.
Impresión: Control de nódulo pulmonar estable en tamaño.